TC de tórax
Hallazgos: Vía aérea principal permeable. Engrosamiento nodular difuso de la pared traqueal, con algunas calcificaciones, con respeto de la membrana posterior. Compromiso pulmonar bilateral extenso caracterizado por vidrio esmerilado parcheado periférico bilateral, que se acompaña de algunas áreas de empedrado y focos de condensación en la misma distribución en las bases. No se observa derrame pleural. Grandes vasos mediastínicos de calibre conservado. Corazón de tamaño normal, no se observa derrame pericárdico. Calcificación del anillo mitral y de número de la válvula aórtica. No se observaron adenopatías. Hernia hiatal por deslizamiento. Sin lesiones óseas de carácter agresivo. Disminución difusa de la densidad hepática, compatible con esteatosis. Lesión hipodensa hepática en el segmento V, que puede corresponder a quiste.
Impresión: Hallazgos pulmonares altamente sugerentes de neumonía Covid 19. Engrosamiento nodular parietal traqueal compatible con traqueobroncopatía osteocondroplástica.